TC de tórax
Antecedentes: Policontuso, contusión hemitórax y hemiabdomen izq. dolor línea media columna lumbar.
Descripción de hallazgos: Vía aérea principal permeable. No se observan imágenes de condensación pulmonar ni nódulos mayores a 6 mm de diámetro. Aisladas opacidades peribronquiolares en el segmento apical del lóbulo superior derecho, inespecíficas. Leve enfisema paraseptal en lóbulos superiores. Superficies pleurales y pericardio sin alteraciones. Corazón de tamaño normal. Grandes vasos mediastínicos de trayecto y calibre normales, permeables. No se observa linfonodos mediastínicos mayores a 10 mm de diámetro. Esqueleto torácico sin lesiones óseas traumáticas ni destructivas.
Impresión: Enfisema pulmonar.